TC DE TÓRAX
DESCRIPCIÓN DE HALLAZGOS: Adecuada opacificación de la arteria pulmonar y sus ramas principales, identificando un defecto de llene central en la rama arterial para segmento anteromedial del lóbulo inferior izquierdo. Tronco arterial pulmonar de calibre conservado, mide 28 mm de diámetro. Restantes grandes vasos mediastínicos de calibre y trayecto conservados. Arterias bronquiales de calibre normal. Corazón de tamaño no normal. No se reconoce signos de sobrecarga ventricular derecha. Ateromatosis calcificada de vasos coronarios. No se observa derrame pericárdico. Múltiples adenopatías hiliares, y mediastínicas, de hasta 17 mm, de mayor número y tamaño que en estudio previo. Vía aérea central permeable. Bandas atelectásicas basales. Han aparecido nódulos sólidos bilaterales, algunos con morfología triangular, como por ejemplo uno de 9 mm ubicado en el segmento basal posterior del polo inferior derecho (imagen 178). No se identifica focos de condensación. Derrame pleural laminar izquierdo. No se reconoce lesiones óseas infiltrativas.
IMPRESIÓN DIAGNÓSTICA: Tromboembolismo pulmonar de aspecto reciente de la rama arterial para segmento anteromedial del lóbulo inferior izquierdo, sin signos de sobrecarga ventricular derecha. Derrame pleural laminar izquierdo. Aparición de nódulos pulmonares bilaterales y adenopatías hiliares y mediastínicas, que puede tener origen secundario. Ateromatosis coronaria.